Informe de TC de tórax
Hallazgos: Arbol traqueo-bronquial principal permeable. Tubo endotraqueal con su extremo a 40 mm de la carina. Condensacion asociada a atelectasia de los segmentos superiores de los lóbulos inferiores y de los segmentos basales posteriores de los lóbulos inferiores, de menor tamaño que en examen previo.Ya no se visualiza el foco de condensación en el segmento lateral del lóbulo medio visualizado en examen previo. No se observa derrame pleural. Grandes vasos medistínicos de trayecto y calibre normales. Catéter venoso central yugular derecho con su extremo en auricula derecha. Corazon de tamaño nornal. Pericardio sin alteraciones. Linfonodos mediastínicos de tamaño normal. Sondas enterales avanzadas hasta el abdomen. Esqueleto torácico sin lesiones.
Impresión: Focos bilaterales de condensacion asociada a atelectasia, de menor tamaño que en examen previo.